Hallazgos:
Insuficiente inspiración pulmonar, que degrada la calidad de imagen. Tráquea y bronquios de calibre normal, permeables. Bandas atelectásicas en segmentos posterior de lóbulo superior y superior del lóbulo inferior a derecha. No se identifica áreas de condensación. Pequeño nódulo de 2 mm en el segmento apical de lóbulo superior derecho (imagen 121, serie 1). Corazón de tamaño conservado. Calcificaciones en el anillo valvular mitral y en arterias coronarias. Grandes vasos mediastínicos permeables, impresiona de calibre conservado. Placas de ateroma calcificadas parietales aórticas escasas. No se identifican adenopatías en mediastino ni hiliares. Adenopatías axilares y retropectorales derechas de hasta 17 mm. Discreta hernia del hiato por deslizamiento. Nódulo sólido espiculado mamario derecho de 30 mm, que en su porción más caudal contacta y retrae el plano cutáneo. No se identifica lesiones óseas destructivas. Nódulo hipodenso en el lóbulo tiroideo derecho.

Impresión:
Nódulo mamario derecho de aspecto neoplásico, concordante con antecedentes clínicos, asociado adenopatías axilares y retropectorales derechas. Pequeño nódulo pulmonar del lóbulo superior derecho, de naturaleza indeterminada. Ateromatosis aortocoronaria. Discreta hernia del hiato por deslizamiento.